Informe de TC de tórax

Hallazgos:
Vía aérea principal permeable. Secreciones en el tercio superior de la tráquea. Leve engrosamiento bronquial, mayor a derecha. Ascenso del hemidiafragma derecho ascociado a disminución de volumen pulmonar ipsilateral, con bandas atelectásicas difusas. Cambios postquirúrgicos en el segmento posterior del LSD. Nódulos conocidos del segmento lateral del LM y del segmento basal lateral del LII (im 46, im 83) sin cambios. No han aparecido nuevos nódulos. No se observan imágenes de condensación. Engrosamiento pleural nodular derecho de aspecto neoplásico, de significativa mayor extensión y grosor, siendo este máximo en una prolongación hacia el mediastino anterior que mide 30 mm, a la altura del tercer arco costal anterior, asociado a la aparición de líquido pleural laminar. Pleura izquierda y pericardio sin alteraciones. No se aprecia derrame pericárdico. Corazón de tamaño normal. Calcificaciones coronarias. Grandes vasos mediastínicos de trayecto y calibre normales. Pequeñas calcificaciones aorticas y de vasos supraaorticos. Linfonodos prevasculares, paracardíacos derechos y subcarinales de hasta 10 mm de diámetro menor, de mayor tamaño que en examen previo (el mayor medía 6 mm). Aumento de tamaño de linfonodos retropectorales derechos de 4 a 7 mm de eje menor. Lesión lítica del cuerpo vertebral de T10, acuñamiento anterior de L1 y lesión esclerotica parcialmente visible del cuerpo vertebral de L2. Compromiso lítico cortical de la 3ª costilla anterior y del 8° arco costal derechos. Catéter venoso yugular derecho con extremo distal en aurícula derecha.

Impresión diagnóstica:
Adenopatías mediastínicas y retropectorales derechas. Metástasis óseas vertebrales y costales, según lo descrito. Nódulos pulmonares derechos, sin cambios.